INFORME DE TC DE TÓRAX
DESCRIPCIÓN DE HALLAZGOS: Vía aérea principal permeable. No se observa imágenes de condensación. No se observa derrame pleural. Grandes vasos mediastínicos de calibre y trayecto normales. No se observa defectos de llene sugerentes de trombos en las ramas arteriales pulmonares principales. Corazón de tamaño normal. Linfonodos mediastínicos de tamaño normal.
IMPRESIÓN: Examen sin hallazgos patológicos.